Tomografía computada de tórax

Hallazgos:
Árbol traqueobronquial principal permeable. Extenso compromiso pulmonar caracterizado por opacidades parcheadas en vidrio esmerilado asociado a retículo y algunos focos de condensación de predominio subpleural y en lóbulos inferiores, algunos focos redondeados. Bandas subpleurales y opacidades de morfología en atolón especialmente hacia lóbulo inferior derecho. No se identifican nódulos sospechosos. No se observa derrame pleural ni neumotórax. Corazón de tamaño normal. No se observa derrame pericárdico. Mínima calcificación parietal de la raíz y arco aórtico. Grandes vasos mediastínicos de calibre normal. El tronco de la arteria pulmonar mide 24 mm. No se observan adenopatías mediastínicas. No se observan lesiones óseas de aspecto agresivo. Nódulo subcutáneo de 6 mm en el aspecto medial de la mama derecha. Esteatosis hepática.

Impresión:
Hallazgos compatibles con extensa neumonía multifocal, en patrón reportado como típico de COVID 19.